Tomografía computada de tórax

Descripción de hallazgos:
Examen técnicamente adecuado, con buena opacificación de la arteria pulmonar y sus ramas. No se observan defectos de llene en el árbol arterial pulmonar compatibles con trombos. Tronco de la arteria pulmonar de 22 mm de diámetro. Cámaras cardiacas de tamaño conservado, con relación VD/VI < 1. Grandes vasos mediastínicos sin alteraciones.Aorta ascendente mide 34 mm y descendente 21 mm. Catéter venoso central yugular derecho con extremo distal en vena cava inferior No se observan linfonodos mediastínicos aumentados de tamaño. Superficies pleurales y pericardio sin alteraciones. Árbol traqueo-bronquial principal permeable. Tubo endotraqueal a 34mm de la carina. Sin imágenes de condensación ni nódulos solidos mayores a 3 mm Bandas subsegmentarias basales posteriores Esqueleto torácico sin lesiones. En segmento visualizado de riñon izquierdo se identifica microlitiasis 2.5 mm no obstructiva Sonda transesofagia avanzada hasta estomago

Impresión:
Examen sin evidencias de tromboembolismo pulmonar. Microlitisis renal izquierda no obstructiva